Hallazgos:
Árbol tráqueo-bronquial principal permeable. Compromiso pulmonar difuso caracterizado por enfisema de distribución preferente centro-lobulilllar y en lóbulos superiores, asociado a áreas de aumento de la densidad en vidrio esmerilado, de distribución periférica. No observo áreas de panalización. Nódulo no calcificado de 2 mm en el segmento lingular inferior. Dos nódulos calcificados de 4 y 5 mm en ambos lóbulos superiores. No observo adenopatías mediastínicas. La aorta, arteria pulmonar presentan calibre conservado, hay ateromatosis a placas no calcificadas del arco y aorta descendente. No observo alteraciones pericárdicas. Corazón de tamaño normal.

Impresión diagnóstica:
Diminuto nódulo pulmonar, más probablemente de naturaleza benigna. Granulomas calcificados en lóbulos superiores. Enfisema y compromiso pulmonar difuso concordante con enfermedad relacionada al tabaco. Correlacionar con antecedentes clínicos.